Tomografía computada de tórax

Hallazgos:
Árbol tráqueo-bronquial principal permeable. Grandes vasos mediastínicos de trayecto y calibre normal. Bandas atelectasicas en ambos lóbulos inferiores. Nódulo de 18 mm de diámetro, perihiliar en segmento basal medial del lóbulo inferior derecho (medición anterior 15 mm) Se observa linfonodos subcarinal de 24 mm de diámetro transverso (medición anterior 22 mm ). El diámetro A-P de esta lesión aumento de 21 a 24 mm-. Adenopatías hiliares derechas de 13 mm (medición anterior 9 mm). No se observa derrame pleural. Corazón de tamaño normal.

Impresión:
Nódulo pulmonar del segmento basal media y adenopatias subcarianales e hiliares derechas, con discreta progresión respecto a exámen previo.